Informe de TC de tórax

Hallazgos:
Árbol traqueo bronquial principal permeable. Bandas retractiles de aspecto cicatricial en ambos ápices pulmonares, asociadas a bronquiectasias, mayores en el lóbulo inferior izquierdo sin cambios significativos. No se observan focos de condensación. Nódulo cavitado de 6 mm en el segmento superior del LSI (imagen 49), sin cambios. No se observan otros nódulos mayores de 4 mm. Superficies pleurales y pericardio sin alteraciones. Corazón de tamaño normal. Grandes vasos mediastinicos de calibre y trayectos normales. El tronco de la arteria pulmonar mide 26 mm. No se observan linfonodos mediastinicos mayores de 10 mm de diámetro menor. No se observan lesiones óseas destructivas ni traumáticas evidentes.

Impresión diagnóstica:
Cambios cicatriciales en ambos ápices pulmonares. Bronquiectasias en el LSI. Nódulo pulmonar cavitado izquierdo, sin cambios en los controles.